Tomografía computada de tórax

Descripción de hallazgos:
Vía aérea principal permeable. No se observa focos de condensación. Atelectasia de los segmentos basales de los lóbulos inferiores. Leve engrosamiento septal liso y del intersticio axial pulmonar bilateral. Tenue vidrio esmerilado peribroncovascular en los lóbulos superiores. Dos nódulos sólidos de 5 y 6 mm en el segmento apicoposterior del lóbulo superior izquierdo (108 y 152), que no estaban presentes en examen previo. Derrame pleural bilateral de leve cuantía. Corazón de tamaño normal. No se identifica derrame pericárdico. Grandes vasos mediastínicos de trayecto y calibre normales. Leve dilatación de arterias bronquiales hasta 3 mm. Vía venosa central de inserción periférica con extremo distal en vena cava superior. No se observan linfonodos mediastínicos aumentados de tamaño. No se identifica lesiones óseas traumáticas ni destructivas.

Impresión diagnóstica:
Derrame pleural bilateral de leve cuantía. Signos de edema pulmonar. Pequeños nódulos pulmonares del lóbulo superior izquierdo de naturaleza indeterminada.